TC de tórax

Descripción de hallazgos:
Árbol traqueo-bronquial principal permeable. Escasas secreciones traqueales. No se observa imágenes de condensación. Pequeñas opacidad nodulares subpleurales de 5 mm y 3 mm en LSD (imágenes 47 y 74) y otro de 3 mm en el segmento superior del LII (imagen 111), que impresionan corresponder a linfonodos intrapulmonares. Superficies pleurales y pericardio sin alteraciones. Corazón de tamaño normal.. Grandes vasos mediastínicos de trayecto y calibre normales. Placas de ateroma hipodensas en arco aórtico y aorta descendente. No se observan adenopatías mediastínicas, hiliares ni axilares. Pequeños linfonodos paracardíacos derechos de hasta 3 mm. Reservorio de QMT subcutáneo pectoral derecho, con extremo distal del catéter en vena cava superior. Lesión de patrón mixto, predominantemente esclerótica, de bordes bien delimitados en el cuerpo vertebral de T10. Fractura de la plataforma superior de T8.

Impresión:
Estudio sin evidencia de diseminación pulmonar de primario conocido. Lesión mixta predominantemente esclerótica en el cuerpo vertebral de T10, que dado los antecedentes puede corresponder a un implante secundario. Fractura de la plataforma superior del cuerpo vertebral T8. Ateromatosis aórtica..